INFORME DE TC DE TÓRAX
HALLAZGOS: Árbol tráqueo-bronquial principal permeable. Tubo endotraqueal en posición adecuada. Linea venosa en vena cava superior. Sonda transesofágica avanzada hasta abdomen. Grandes vasos mediastínicos de trayecto y calibre normal. Banda atelectásica del lóbulo inferior derecho. Derrame pleural izquierdo de moderada cuantía, con condensación y atelectasia de segmentos basales del lóbulo inferior izquierdo. No se observa linfonodos mediastínicos aumentados de tamaño. Corazón de tamaño normal.
IMPRESIÓN: Derrame pleural izquierdo con condensación y atelectasia pasiva de segmentos basales del lóbulo inferior.